Hallazgos:
Vía aérea principal permeable. Engrosamiento difuso de las paredes bronquiales. Enfisema pulmonar centrolobulillar confluente y paraseptal sustancial, de predominio superior. Distorsión de la arquitectura pulmonar, con presencia de opacidades reticulares asociadas a bronquiolectasias bronquiectasias por tracción, con algunos pequeños focos de panal, de distribución periférica y leve predominio basal. No se observa focos de condensación. Opacidad pulmonar focal sólida de contornos espiculados en el segmento apical del lóbulo superior derecho, cuya mayor dimensión es 25 mm. Nódulo sólido subpleural de 9 mm en el segmento posterior del lóbulo superior derecho (108). Nódulo calcificado apical derecho, benigno. No se observa derrame pleural. Grandes vasos mediastínicos permeables. Extensas placas de ateroma parcialmente calcificadas parietales aórticas y en troncos supraaórticos, algunas de superficie ulcerada en el arco y la aorta descendente. El tronco arterial pulmonar de calibre normal, sin embargo, las ramas principales están dilatadas. Corazón de tamaño normal, no se observa derrame pericárdico. Finas calcificaciones en la válvula aórtica. Pequeños nódulos tiroideos hipodensos bilaterales. Linfonodos hiliares bilaterales aumentados de tamaño hasta 12 mm. Linfonodos subaórticos de 8 mm. Linfonodos hiliares derechos y subcarinal calcificados. Sin lesiones óseas de carácter agresivo. Cálculos calcificados en el lumen vesicular. Nódulos hipodensos renales bilaterales de aspecto quístico.

Impresión:
Extenso enfisema y enfermedad pulmonar difusa con elementos de fibrosis. Opacidad pulmonar focal del lóbulo superior derecho, sospechosa de una lesión neoplásica. Nódulo pulmonar subpleural derecho de naturaleza indeterminada. Adenopatías hiliares bilaterales. Ateromatosis aortocoronaria. Colelitiasis. Pequeños nódulos tiroideos.